TC de tórax

Hallazgos:
Estructura ósea conservada. No observo lesiones óseas traumáticas ni destructivas, así como tampoco fusiones costales. Mínima inclinación esternal en su tercio distal, no mayor de 5°, con el lado derecho más alto, y una discreta incurvación de los cartílagos costales bajos a derecha. Cuerpos vertebrales dorsales de altura conservada, sin evidencia de malformaciones, adecuado alineamiento del muro posterior. Árbol traqueobronquial principal permeable, parénquima pulmonar insuflados, sin imágenes de condensación, ni nódulos. Superficies pleurales, pericardio sin alteraciones.

Impresión diagnóstica:
Sa